Tomografía computada de tórax
Descripción de hallazgos: Pulmones adecuadamente insuflados. No se observa imágenes de condensación. Cambios de aspecto postquirúrgico en el segmento apicoposterior del lóbulo superior izquierdo, sin cambios. Nódulo sólido en el segmento basal lateral derecho, de 6 mm (imagen 226) y pequeño nódulo parcialmente calcificado en lóbulo medio (imagen 199), sin cambios. No se observa nódulos de reciente aparición. Superficies pleurales y pericardio sin alteraciones. Silueta cardiaca de tamaño normal. Grandes vasos mediastínicos de calibre conservado. El tronco de la arteria pulmonar mide 26 mm. Reservorio de quimioterapia en tejido celular subcutáneo supraclavicular derecho, con extremo distal insinuado en aurícula derecha. No se observa linfonodos mediastínicos, supraclaviculares ni axilares aumentados de tamaño. Esqueleto torácico sin lesiones destructivas.
Impresión: Nódulo pulmonar basal derecho, de naturaleza indeterminada, sin cambios.